Tomografía computada de tórax
Hallazgos: Árbol traqueobronquial principal permeable. No se observa focos de condensación. Nódulo subsólido en el segmento apical del lóbulo superior derecho de 4 mm, sin cambios (imagen 72). No han aparecido nuevos nódulos. Incurvación broncovascular y material de sutura en el lóbulo inferior izquierdo, sin cambios. No se observa derrame pleural ni pericárdico. Corazón de tamaño normal. Grandes vasos mediastínicos de calibre y trayecto conservado. Reservorio de quimioterapia en región pectoral izquierda, con extremo distal del catéter en vena cava superior. Linfonodos mediastínicos de tamaño normal. No se identifican lesiones de aspecto infiltrativo en esqueleto torácico.
Impresión: Nódulo pulmonar del lóbulo superior derecho estable. Cambios postquirúrgicos de metastasectomía en el lóbulo inferior izquierdo.